TC de tórax
Descripción de hallazgos: Se obtuvo una adecuada representación del tronco y de las ramas de arteria pulmonar. Se observa defectos intraluminales parcialmente oclusivos en la bifurcación de la rama principal izquierda, y rama lobar para el lóbulo medio. El diámetro de la arteria pulmonar es de 29 mm. La relación de diámetro entre ventrículo derecho y ventrículo izquierdo es mayor a 1. Aorta torácica con extensa calcificación, al igual que los troncos supraaórticos, sin evidencias de disección. Pulmones poco insuflados, con moderado enfisema de distribución preferente centro lobulillar que predomina en los lóbulos superiores, y atelectasia pasiva compresiva de los segmentos basales de ambos lóbulos inferiores en el espesor de las cuales se identifica áreas hipodensas y tumefactas que deben corresponder a infartos pulmonares. Derrame pleural bilateral, de cuantía leve a izquierda y moderada a derecha. Tráquea y bronquios principales permeables. No hay derrame pericárdico. Marcapaso en la pared torácica superior izquierda con electrodos a nivel de la orejuela, y región apical del ventrículo derechos. Sonda enteral por esófago torácico con extremo distal dirigido al abdomen. Fracturas por aplastamiento del cuarto, sexto y décimo cuerpos vertebrales dorsales.
Impresión diagnóstica: Tromboembolismo pulmonar bilateral multisegmentario. Signos de sobre carga del ventrículo derecho. Derrame pleural bilateral, atelectasias basales, en el espesor de los cuales se reconocen algunos infartos pulmonares. Extensa ateromatosis calcificada en la aorta torácica y las arterias coronarias. Fracturas vertebrales flexo-compresivas.